Tomografía computada de tórax

Descripción de hallazgos:
Examen técnicamente limitado por artefacto de movimiento, en estas condiciones: Árbol traqueo-bronquial principal permeable. Tubo endotraqueal en posición baja, a 6 mm de la carina, con extremo distal insinuándose en bronquio fuente derecho. Se identifica una pérdida de continuidad parietal en el aspecto lateral derecho del tercio medio de la tráquea (imagen 97) que determina leve neumomediastino que se extiende hacia región cervical, más acentuado a izquierda. Focos de condensación atelectásicos en segmentos posteriores de ambos lóbulos inferiores, de menor tamaño en comparación a estudio previo. Superficies pleurales sin alteraciones. Corazón de tamaño normal. Grandes vasos mediastínicos de trayecto y calibre normales. Catéter venoso central de inserción yugular derecha con extremo distal en aurícula derecha. No se observan linfonodos mediastínicos aumentados de tamaño. No se observan lesiones óseas de aspecto infiltrativo en el esqueleto torácico. Focos de enostosis en cabeza humeral izquierda. Sonda nasoenteral con extremo distal en estomago. Elementos de sutura en curvatura mayor del estomago.

Impresión:
Lesión traqueal asociada a neumomediastino y enfisema subcutáneo cervical. Focos de condensación atelectásicos en ambos lóbulos inferiores, de menor tamaño que en estudio previo.